TC de tórax
Hallazgos: Tráquea y bronquios principales permeables. Engrosamiento difuso de las paredes bronquiales, con algunas impactaciones mucosas en la vía aérea distal de las bases. Cambios post quirúrgicos de lobectomía superior izquierda. Aumento compensatorio de volumen del lóbulo superior derecho. No se observa imágenes de condensación. Persisten atelectasias subsegmentarias apicales izquierdas y bibasales. Nódulo completamente calcificado de 9 mm en el segmento superior del lóbulo inferior derecho y otros pequeños nódulos calcificados bilaterales, benignos. No se observa nódulos sospechosos. Escasos nódulos centrolobulillares periféricos en el lóbulo superior derecho y lóbulo medio. Se ha resuelto el engrosamiento septal pulmonar izquierdo. Leve derrame y engrosamiento pleural izquierdo, de menor cuantía que en previo. No se observa linfonodos mediastínicos aumentados de tamaño. Linfonodo axilar izquierdo de 9 mm, redondeado, inespecífico, de menor tamaño. Corazón de tamaño normal. Persiste derrame pericárdico, de escasa cuantía, sin cambios. Grandes vasos del mediastino de calibre normal. Calcificaciones parietales aórticas marginales. Tiroides de tamaño conservado, sin lesiones evidentes. Esqueleto torácico sin lesiones destructivas. Disminución de la densidad hepática, compatible con esteatosis. Nódulo hepático hipodenso de aspecto quístico de 19 mm en el segmento II.
Impresión: Leve derrame pleural izquierdo y leve derrame pericárdico, en disminución. Resolución de engrosamiento septal pulmonar izquierdo. Escasos nódulos centrolobulillares del pulmón derecho, de aspecto inflamatorio. Ateromatosis aórtica.